Informe de TC de tórax

Hallazgos:
Tráquea y bronquios permeables. Nódulo de vidrio esmerilado puro en el segmento posterior del lóbulo superior derecho, (Imagen 126) de similar tamaño y características que en estudio previo. No se observan nuevos nódulos pulmonares ni foco de condensación. Tampoco se visualiza derrame pleural ni pericárdico. Corazón de tamaño normal. Grandes vasos mediastínicos de diámetro conservado. No se identifican linfonodos mediastínicos mayores a 10 mm. Cambios degenerativos difusos en la columna vertebral. Hernia diafragmática anteromedial paracardíaca derecha con contenido adiposo no complicada, sin cambios.

Impresión diagnóstica:
Nódulos subsólido del lóbulo superior derecho, estable.